TC DE TÓRAX

HALLAZGOS:
Conglomerado de adenopatías axilares izquierdas, el mayor de ellas de hasta 20 mm. Adenopatía infraclavicular izquierda de 12 mm. Adenopatía supra aórtica en mediastino alto, de 9 mm. Adenopatía paratraqueal inferior derecha de 14 mm. Adenopatías en ambos hilios pulmonares, la de mayor tamaño en el hilio derecho mide 15 mm. Árbol traqueo-bronquial principal permeable. No se observan imágenes de condensación ni nódulos mayores a 4 mm. Pericardio sin alteraciones. Engrosamiento focal pleural, que no realza al medio de contraste, que se extiende e infiltra el arco costal postero-lateral de la 5° costilla izquierda, produciendo osteolisis a este nivel. Fractura parcialmente consolidada del arco lateral de la quinta costilla derecha. Corazón de tamaño normal. Grandes vasos mediastínicos de trayecto y calibre normales.

IMPRESIÓN DIAGNÓSTICA:
Lesión focal pleural de aspecto neoplasico, que compromete el arco costal posterolateral de la 5° costilla izquierda. Adenopatías axilares izquierdas , mediastínicas, en ambos hilios pulmonares compatible con cuadro linfoproliferativo. Fractura costal derecha.